INFORME DE TC DE TÓRAX
HALLAZGOS: Vía aérea principal permeable. No se observa imágenes de condensación. No se observa derrame pleural. Grandes vasos mediastínicos de calibre conservado. Corazón de tamaño conservado. Linfonodos mediastínicos de tamaño normal. Adenopatia yugular baja izquierda de 1 cm.
IMPRESIÓN: Adenopatia cervical del grupo IV izquierdo.